INFORME DE TC DE TÓRAX

HALLAZGOS:
Examen técnicamente adecuado, con buena opacificación de la arteria pulmonar y sus ramas. No se observan defectos de llene en el árbol arterial pulmonar compatibles con trombos. Tronco de la arteria pulmonar de 27 mm de diámetro. Cámaras cardiacas de tamaño conservado, con relación VD/VI < 1. Grandes vasos mediastínicos sin alteraciones. No se observan linfonodos mediastínicos aumentados de tamaño. Superficies pleurales y pericardio sin alteraciones. Árbol traqueo-bronquial principal permeable. Masa de contorno mal definidos, de aspecto neoplásico en el hilio derecho, mide aproximadamente 38 mm de diámetro mayor, que impresiona corresponder a un conglomerado de adenopatías por donde atraviesan las estructuras vasculares determinando leve disminución del calibre, sin provocar obstrucción. Lesión lítica en el cuerpo vertebral de T11 y que mide 36 mm y que destruye la cortical a los elementos posteriores del cuerpo vertebral, que tiene densidad partes blandas. Otra lesión sólida de partes blandas destructiva del arco vertebral de la séptima costilla derecha, que mide 40 mm. Fractura del arco costal de la octava costilla derecha.

IMPRESIÓN:
Examen sin evidencias de tromboembolismo pulmonar. Conglomerado de adenopatías en el hilio renal derecho, aspecto neoplásico. Lesiones líticas en el cuerpo vertebral de T11 y del arco vertebral de la séptima costilla derecha, compatible con implantes secundarios.